DESCRIPCIÓN DE HALLAZGOS:
Examen técnicamente adecuado, con buena opacificación de la arteria pulmonar y sus ramas. En ambas arterias pulmonares se identifica defectos de llene compatibles con trombos de aspecto agudo que obstruyen casi en la totalidad el lumen. Los trombos se extienden a derecha desde la arteria pulmonar a las ramas para el lóbulo medio y lóbulo inferior ipsilateral, y a izquierda, desde la arteria pulmonar a las ramas para el lóbulo superior e inferior. El tronco de la arteria pulmonar mide 24 mm de diámetro. Las cámaras cardiacas presentan una relación de diámetro VD/VI > 1 con aplanamiento del septo. No se observan linfonodos mediastínicos aumentados de tamaño. Superficies pleurales y pericardio sin alteraciones. Árbol traqueo-bronquial principal permeable. Pulmones adecuadamente insuflados, se identifican focos de condensación y áreas en vidrio esmerilado en los segmentos posteriores y laterales de ambos lóbulos inferiores asociados a halo en vidrio esmerilado. Esqueleto torácico sin lesiones traumáticas o destructivas Vesícula parcialmente visualizada con imágenes densas sugerente de colelitiasis.

IMPRESIÓN:
Tromboembolismo pulmonar agudo de ambas arterias pulmonares asociado a signos de sobrecarga derecha. Focos de condensación con áreas en vidrio esmerilado en los segmentos posteriores y laterales de ambos lóbulos inferiores que dado el contexto clínico podrían corresponder a focos de infarto pulmonar y hemorragia alveolar. Colecistolitiasis.